Informe de TC de tórax
Descripción de hallazgos: Árbol Traqueo-bronquial principal permeable. No se identifican imágenes de condensación ni nódulos pulmonares mayores de 3 mm. Escasos quistes enfisematosos aislados en lóbulos superiores. Pericardio sin alteraciones. No se observa derrame pleural. Grandes vasos mediastínicos de calibre y trayecto normales. Escasas placas hipodensas en aorta descendente y arteria subclavia izquierda. Corazón de tamaño normal. No se identifican linfonodos mediastínicos ni axilares aumentados de tamaño. Esqueleto torácico sin lesiones de aspecto destructivo ni infiltrativo evidentes.
Impresión: Leve ateromatosis aórtica y de vasos supraaórticos.